Tomografía computada de tórax

Hallazgos:
Árbol traqueobronquial principal permeable. Foco de condensación en el segmento basal posterior del lóbulo inferior derecho. Finas bandas atelectásicas bibasales, de la língula y lóbulo medio. No se identifican nódulos mayores de 5 mm. Superficie pleural y pericardio sin alteraciones. Corazón de tamaño normal. Calcificaciones de la válvula aórtica. Placas de ateroma calcificadas de la aorta torácica y arterias coronarias. Linfonodos mediastínicos de tamaño normal. Secuelas de fracturas costales bilaterales, mayor a derecha. Múltiples granulomas calcificados esplénicos.

Impresión:
Foco de condensación basal posterior derecho. Ateromatosis de aorta torácica y arterias coronarias. Enfermedad cálcica de la válvula aórtica. Secuelas de fracturas costales bilaterales.